TC de tórax
Hallazgos: Examen técnicamente adecuado, con buena opacificación de la arteria pulmonar y sus ramas. No se observan defectos de llene en el árbol arterial pulmonar compatibles con trombos. Tronco de la arteria pulmonar de 38 mm de diámetro. La rama principal pulmonar derecha presenta una dilatación fusiforme de hasta 31 mm. Arterias segmentarias bilaterales dilatadas en comparación con bronquio. Cardiomegalia, con relación VD/VI < 1. La pared libre del VD es de grosor conservado. Ateromatosis cálcica coronaria. Reflujo del medio de contraste hacia la vena cava inferior. Grandes vasos mediastínicos sin alteraciones. Leve ateromatosis cálcica aórtica. No se observa dilatación de las arterias bronquiales. No se observan linfonodos mediastínicos aumentados de tamaño. Superficies pleurales y pericardio sin alteraciones. Árbol traqueo-bronquial principal permeable. Pulmones sin imágenes de condensación ni nódulos. Atelectasias subsegmentarias de predominio bibasal mayores a izquierda. En especial no se observa patrón en mosaico. Esqueleto torácico sin lesiones. En los segmentos abdominales visibles se identifica colelitiasis, divertículos de colon no complicados.
Impresión: Examen sin evidencias de tromboembolismo pulmonar. Dilatación de la arteria pulmonar principal y ramas bilaterales según lo descrito asociado a reflujo de contraste hacia vena cava inferior, hallazgos que puede estar en contexto de hipertensión pulmonar. Cardiomegalia. Ateromatosis cálcica aortocoronaria. Colelitiasis. Divertículos de colon sin signos de complicación.